TOMOGRAFÍA COMPUTADA DE TÓRAX
HALLAZGOS: Tráquea y bronquios principales permeables. Pequeñas opacidades nodulares en región apical del lóbulo superior derecho. Imagen de condensación de aspecto atelectásico de los segmentos basal posterior y medial de lóbulo inferior izquierdo, asociado a leve derrame pleural, sin signos de loculación. Atelectasias subsegmentarias en base pulmonar derecha también con leve derrame. Grandes vasos mediastínicos de trayecto y calibre normal. Placas parietales calcificadas en la aorta y arterias coronarias. No se identifica adenopatías mediastínicas. Corazón de tamaño límite. Mínimo derrame pericárdico. Esqueleto óseo torácico sin lesiones de aspecto agresivo. Espondilosis de la columna dorsal y lumbar, con disminución de altura del aspecto anterior de un cuerpo vertebral dorsal bajo.
IMPRESIÓN: Condensación de aspecto atelectásico basal izquierdo. Pequeñas opacidades nodulares apicales derechas posiblemente inflamatorias. Derrame pleural bilateral leve, sin signos de loculación. Ateromatosis de la aorta y arterias coronarias. Mínimo derrame pericárdico.